TOMOGRAFÍA COMPUTADA DE TÓRAX
HALLAZGOS: Vía aérea principal permeable. Atelectasia y condensación del segmento basal anterior del lóbulo inferior derecho. Imágenes de relleno alveolar nodulares peribroncovasculares en el segmento del anterior del lóbulo superior izquierdo y en el segmento superior del lóbulo inferior izquierdo, rodeadas de vidrio esmerilado y con leve dilatación bronquiolar. Otras imágenes nodulares peribroncovasculares más pequeñas en los segmentos apical del lóbulo superior derecho y basal anteromedial del lóbulo inferior izquierdo. No se observa derrame pleural. Grandes vasos del mediastino calibre normal. Corazón de tamaño normal, sin derrame pericárdico. No se observaron adenopatías. Sin lesiones óseas de carácter agresivo.
IMPRESIÓN DIAGNÓSTICA: Focos de relleno alveolar bilaterales, que, por sus características pueden corresponder a una infección fúngica angioinvasiva.